HALLAZGOS:
El esófago torácico presenta una sonda que tiene su extremo distal dirigido hacia abdomen, sin alteraciones significativas, en especial no observo colecciones periesofágicas. Aorta torácica de calibre normal con moderado ateroma parcialmente calcificado del arco y segmento descendente. Calcificación severa de arterias coronarias. Arteria pulmonar de calibre normal. No observo adenopatías mediastínicas. Derrame pleural bilateral, de moderada cuantía, sin observar nódulos ni realce de la hojas pleurales. Atelectasia pasiva de segmentos basales de ambos lóbulos inferiores, con bronquios respectivos permeables. No observo nódulos pulmonares sospechosos. No se demostró lesiones óseas destructivas. Vía venosa yugular derecha con extremo distal en vena cava superior. Glándula tiroides aumentada de tamaño, con un nódulo y calcificaciones en el lóbulo tiroideo derecho .

IMPRESIÓN:
Ateromatosis aortocoronaria. Moderado derrame pleural bilateral, atelectasia pasiva parcial de lóbulos inferiores. Nódulo tiroideo.